Hallazgos: Se han instalado dos tubos de drenaje pleural, uno en la base del hemitórax y otro en la región media, a la altura de la cisura menor. Ha disminuido significativamente el derrame pleural al comparar con estudio anterior, el cual se ubica principalmente en la región basal posterior en este control. Escasas burbujas aéreas atrapadas en el espesor del derrame pleural. Atelectasia pasiva en el lóbulo inferior derecho. En el hemitórax izquierdo no se observan alteraciones. Grandes vasos mediastínicos y corazón sin cambios. Circulación pulmonar conservada.
Impresión: Disminución del derrame pleural al comparar con estudio anterior. Disminución de la condensación y atelectasias asociadas.